Tomografía computada de tórax
Hallazgos: Árbol traqueo-bronquial principal permeable. Parénquima pulmonar sin imágenes de condensación ni nódulos. Banda atelectásica subsegmentaria basal izquierda. Opacidades lineales periféricas bibasales, en posible contexto de hipoinsuflación. Corazón de tamaño conservado. No se observa derrame pericárdico. Grandes vasos mediastínicos de trayecto y diámetro normales. No se observan linfonodos mediastínicos aumentados de tamaño. No se observa derrame pleural ni neumotórax. Cambios postquirúrgicos de esternotomía, con alambres de sutura continuos.
Impresión: Banda atelectásica subsegmentaria basal derecha. Cambios postquirúrgicos de transplante cardiaco.